Informe de TC de tórax
Descripción de hallazgos: No se observan defectos de llene en el árbol arterial pulmonar compatibles con trombos. Tronco de la arteria pulmonar de 28 mm de diámetro. Cámaras cardiacas de tamaño conservado, con relación VD/VI < 1. Grandes vasos mediastínicos de calibre normal. Placas ateromatosas aórticas calcificadas. No se observan linfonodos mediastínicos aumentados de tamaño. Superficies pleurales y pericardio sin alteraciones. Árbol traqueo-bronquial principal permeable. Nódulo subsólido en el segmento lateral del lóbulo medio de 6mm (imagen 185). No se observan imágenes de condensación. Atelectasias subsegmentarias bialterales. Esqueleto torácico sin lesiones traumáticas ni infiltrativas evidentes.
Impresión: Examen sin evidencias de tromboembolismo pulmonar. Nódulo subsólido en el lóbulo medio que se sugiere controlar. Atelectasias subsegmentarias bialterales. Ateromatosis aórtica.